Informe de TC de tórax
Hallazgos: Tráquea y bronquios principales de calibre normal, permeables. Importante defecto diafragmático que compromete el hiato esofágico y hemidiafragma izquierdo, que mide 8 cm anteroposterior y 9 cm de diámetro transverso, con ascenso de tejido adiposo, asas de intestino delgado y colon transverso, que no es visible en el estudio previo, determina atelectasia completa lóbulo inferior ipsilateral. Lóbulo superior izquierdo y pulmón derecho sin evidencia de nódulos pulmonares mayores de 5 mm ni áreas de condensación. Leve derrame pleural izquierdo, de menor cuantía respecto del estudio previo. Corazón de tamaño normal. Arteria pulmonar de calibre normal. Aorta de calibre y trayecto normales. No se identifican adenopatías mediastínicas ni axilares. Esófago - gastro anastomosis, con estómago ascendido al tórax. No se observa lesiones óseas destructivas. Reservorio de quimioterapia con extremo distal de catéter en vena cava superior.
Impresión: Control de Ca de esófago operado, sin evidencia de recidiva local ni compromiso metastásico. Hernia diafragmática izquierda, según lo descrito. Leve menor cuantía del derrame pleural izquierdo.